Antecedentes clínicos de dolor abdominal en estudio. Pérdida ponderal. Hallazgos Tráquea y bronquios de calibre normal, permeables. Moderado enfisema pulmonar centrolobulillar y paraseptal bilateral. Áreas en vidrio esmerilado peribroncovasculares en ambas bases pulmonares asociado pequeña lesiones quísticas pulmonares. Foco fibrótico focal en relaciona columna vertebral en segmento superior del lóbulo inferior derecho. Nódulo poligonal de 6 mm en segmento lingular inferior con características de linfonodo intrapulmonar. No se identifican otras lesiones nodulares pulmonares. No se identifica derrame pleural. Corazón de tamaño y configuración normales. Arteria pulmonar de calibre normal. Aorta de calibre normal, elongada. Tronco vasculares supraaórticos de calibre normales. Origen común de carótida izquierda desde tronco braquiocefálico Linfonodos hiliares bilaterales prominentes de hasta 8 mm. No se identifican adenopatías mediastínicas. Leve dilatación de arterias bronquiales. Aspecto de hemangioma en cuerpo vertebral de T9. No se identifican otras lesiones óseas.
Impresión: Moderado enfisema pulmonar bilateral. Vidrio esmerilado bibasal asociado a lesiones quísticas pulmonar que en contexto clínico pueden corresponder a neumonía descamativa. Imagen nodular lingular a la que probablemente corresponda linfonodo intrapulmonar. Área de fibrosis focal en lóbulo inferior derecho en relación a columna vertebral.